TC de tórax
Hallazgos: Se realiza adquisición helicoidal sin uso de medio de contraste endovenoso. Examen con algunos artefactos por movimientos del paciente. Tráquea y bronquios principales permeables. No se observan focos de condensación, derrame pleural ni neumotórax. No se observan bronquiectasias. Se observa leve ascenso del hemidiafragma izquierdo. Corazón de tamaño normal. No se observa derrame pericárdico.
Impresión: Leve ascenso del hemidiafragma izquierdo. Se sugiere correlacionar clínicamente y comparar con estudios anteriores, con los cuales no se cuenta al momento del informe. Resto del examen sin hallazgos de significado patológico.